Descripción de hallazgos:
Árbol traqueo-bronquial principal permeable. Leve engrosamiento de las paredes bronquiales. No se aprecian focos de condensación. Densidades reticulares basales bilaterales, posiblemente dadas por artefacto de movimiento. Pequeño nódulo sólido de 5 mm en la cisura menor. Leve enfisema paraseptal en ambos lóbulos usuperiores. Superficies pleurales y pericardio sin alteraciones. Corazón de tamaño normal. Grandes vasos mediastínicos de trayecto y calibre normales. Gruesas calcificaciones en la válvula aórtica. Linfonodos paracardiacos bilaterales, mamarios internos y prevasculares de hasta 8 mm en el eje corto. Esqueleto torácico sin lesiones traumáticas ni infiltrativas evidentes. Leves cambios degenerativos de la columna dorsal.

Impresión:
Adenopatías mediastínicas. Calcificaciones de la válvula aórtica.